Hallazgos:
Tráquea y bronquios principales permeables. Pulmones adecuadamente insuflados. Bandas densas de aspecto cicatricial en lóbulo superior izquierdo, lóbulo medio y lóbulo inferior derecho. No se observan imágenes nodulares de condensaciones. Pleura y pericardio sin alteraciones. Corazón de tamaño normal. Grandes vasos mediastínicos de trayecto y calibre conservado. No se observan adenopatías mediastínicas ni hiliares. Expansor mamario izquierda. No se observan lesiones traumáticas o infiltrativas en esqueleto torácico

Impresión diagnóstica:
Control Ca de mama, sin evidencias de diseminación intratorácica. Densidades lineales de aspecto residual en ambos pulmones, las del LSI posiblemente post actínicas.